TC DE TÓRAX
HALLAZGOS: Árbol tráqueo bronquial principal permeable. No se observan imágenes de condensación. Pequeño nódulo sólido subpleural adosado de 7 mm en el segmento anterior del lóbulo superior derecho, de bordes triangulares, con aspecto de linfonodo intra pulmonar. Superficies pleurales y pericardio sin alteraciones. Corazón aumentado de tamaño a expensas del VI. Extensas calcificaciones de la válvula áortica. Aorta ascendente dilatada mide 44 mm de diámetro mayor y dilatación de la porción proximal de la aorta descendente de hasta 38 mm. Placas ateromatosas calcificadas del arco aórtico y de vasos supra aórticos. No se observan placas en aorta ascendente. No se observan linfonodos aumentados de tamaño. No se observan lesiones óseas destructivas en el esqueleto torácico.
IMPRESIÓN: Valvulopatía aórtica. Cardiomegalia. Dilatación de la aorta ascendente y descendente proximal, Ateromatosis del arco aórtico, vasos supra aórticos y arterias coronarias.